Informe de TC de tórax
Descripción de hallazgos: La vena yugular derecha es de buen calibre, permeable. Ausencia de representación de la vena yugular izquierda. No hay representación de las venas subclavias. La vena cava superior se presenta permeable en su mitad craneal, recibiendo del cayado de la vena ácigos que es prominente, presenta una estenosis significativa en la unión cavo atrial franquean por catéter venoso doble lumen cuyo extremo distal se encuentra nivel de la aurícula derecha. Vena cava inferior y seno coronario permeables. Colaterales venosas en la pared torácica, perivertebrales, mamarias internas y del sistema ácigos. Aorta torácica de calibre normal, troncos supraaórticos permeables, se observa una prótesis vascular subcutánea sin flujo en la pared torácica anterosuperior. Corazón de tamaño normal, no se observan trombo auricular. No observo alteración de la pleura, ni el pericardio. Vía aérea central permeable. Pulmones poco insuflados con banda de atelectasia parcial en lóbulos inferiores.
Impresión diagnóstica: Oclusión crónica no recanalizada de ambas venas subclavias y de la yugular interna izquierda. Estenosis crítica de la unión entre la vena cava superior y el atrio derecho, franqueada por catéter de doble lumen. Circulación venosa colateral mediastínica, mamaria interna, de la pared torácica y por el sistema de la vena ácigos.